Hallazgos:
Vía aérea principal permeable. Pulmones con múltiples focos de vidrio esmerilado en los lóbulos inferiores y, en menor medida, en los lóbulos medio y superior izquierdo, exhibiendo distribución predominantemente periférica. No se observan nódulos sospechosos. No se identifica derrame pleural. Corazón de tamaño normal, sin derrame pericárdico. Grandes vasos mediastínicos de calibre normal. No se aprecian linfonodos mediastínicos aumentados de tamaño. Esqueleto torácico sin lesiones traumáticas ni destructivas.

Impresión:
Neumonía multifocal con patrón altamente sugerente de COVID-19.